Informe de TC de tórax
Descripción de hallazgos: Los pequeños nódulos pulmonares poligonales del lóbulo inferior derecho (imagen 221 - 231) y el nódulo del lóbulo inferior izquierdo (imagen 205), no presentan cambios. Foco de fibrosis peri osteofito en el lóbulo inferior derecho, sin cambios. No han aparecido nuevos nódulos pulmonares. Ateromatosis aórtica y coronaria. Corazón de tamaño normal. Pericardio fino. No se observa derrame pleural. Tráquea y bronquios principales permeables.
Impresión diagnóstica: Pequeños nódulos pulmonares de naturaleza determinada, estables en tamaño. Ateromatosis aórtica y coronaria.